INFORME DE TC DE TÓRAX
HALLAZGOS: Árbol tráqueo-bronquial principal permeable. Escasas secreciones traqueales y de los bronquios principales. Grandes vasos mediastínicos de trayecto y calibre normal. Pulmones bien insuflados. Opacidad subpleural del segmento superior del LII. Engrosamiento pleural del hemitórax derecho con áreas nodulares densas con compromiso de la cisura mayor la cual presenta nódulo de 35 x 25 mm de borde lobulado. Engrosamiento pleural de borde irregular en la porción basal anterior del segmento anterior de LSI Nódulos pulmonares: Segmento anterior del lóbulo superior izquierdo 12 mm. y otro de 5 mm. Central en el LSI de 12 mm Segmento superior del LII de 7 mm. Segmento basal anteromedial LII de 5 mm. Segmento apical de LSD de 12 mm. Adenopatía subcarinal de 23 mm. Bronquiectasias del segmento superior de LID. Escaso derrame pleural derecho Corazón de tamaño normal. Mastectomía derecha. Adenopatía infraclavicular izquierda de 16 mm
IMPRESIÓN: Hallazgos compatibles con metástasis pleurales derechas. Nódulos pulmonares sospechosos de enfermedad metástásica. Adenopatías mediastínicas. Derrame pleural derecho leve. Adenopatía infraclavicular izquierda.